HALLAZGOS: Tráquea y bronquios principales permeables. Estructuras vasculares mediastínicas de trayecto y calibre normales. No se observa linfonodos mediastínicos aumentados de tamaño. Pequeños nódulo pulmonares bilaterales sin cambios con respecto a examen previo. El de mayor tamaño ubicado en el segmento apicoposterior de LSI, de 6 mm de diámetro (imagen 29). Escasas imágenes de enfisema centrolobulillar. Grandes vasos mediastínicos de trayecto y calibre normales. Corazón de tamaño normal. Pericardio fino.
IMPRESIÓN: Pequeños nódulos pulmonares bilaterales de naturaleza indeterminada, estables en tamaño.